Hallazgos: Examen técnicamente adecuado, con buena opacificación de la arteria pulmonar y sus ramas. No se observan defectos de llene en el árbol arterial pulmonar compatible con trombos. Tronco de la arteria pulmonar de 17 mm de diámetro. Cámaras cardiacas de tamaño conservado, con relación VD/VI < 1. Grandes vasos mediastínicos sin alteraciones. No se observan linfonodos mediastínicos mayores de 10 mm. No se observan adenopatías hiliares. Leve derrame pleural izquierdo. No se observa derrame pericárdico.. Árbol traqueo-bronquial principal permeable. Pulmones adecuadamente insuflados, con enfisema centroacinar predominantemente en ambos lóbulos superiores. Foco de condensación en el segmento basal lateral del LII. Esqueleto torácico sin lesiones.
Impresión: Examen sin evidencias de tromboembolismo pulmonar. Foco de condensación basal izquierda, asociado a leve derrame pleural. Enfisema pulmonar centrilobulillar difuso.